DESCRIPCIÓN DE HALLAZGOS: Examen técnicamente adecuado, con buena opacificación de la arteria pulmonar y sus ramas. No se observan defectos de llene en el árbol arterial pulmonar compatibles con trombos. Tronco de la arteria pulmonar de 32 mm de diámetro. Cámaras cardiacas de tamaño conservado, con relación VD/VI < 1. Calcificación puntiforme en el origen de la arteria subclavia izquierda. No se observa linfonodos mediastínicos aumentados de tamaño. Linfonodos hiliares derechos de hasta 9 mm. Engrosamiento pleuroapical bilateral. Placas pleurales calcificadas adyacentes al segmento superior del LID. No se observa derrame pleural ni neumotórax. Tampoco derrame pericárdico. Pulmones adecuadamente insuflados, sin imágenes de condensación ni nódulos. Atelectasia parcial de los lóbulos inferiores. Placa pleural parcialmente calcificada alargada de superficie lisa en el lóbulo inferior derecho, de aproximadamente 5,7 cm de longitud por 15 mm de espesor. Engrosamientos pleuroparenquimatosos en la regiones posteriores y laterales de los lóbulos superiores y segmento superior de los lóbulos inferiores. Espondilosis dorsal. Esqueleto torácico sin lesiones de aspecto agresivo.
IMPRESIÓN: Examen sin evidencias de tromboembolismo pulmonar. Leve dilatación del tronco de la arteria pulmonar, que puede reflejar hipertensión pulmonar. Engrosamientos pleuroparenquimatosos en lóbulos superiores, que pueden corresponder a fibroelastosis pleuropulmonar. Placa pleural del lóbulo inferior derecho. Pequeñas adenopatías hiliares derechas.